INFORME DE TC DE TÓRAX
HALLAZGOS: Sepsis de foco desconocido, sospecha de foco abdominal, insuficiencia cardíaca. Se cuenta con tomografía del 4 de diciembre de 2019. Hallazgos. Adquisición en espiración y artefacto de movimiento respiratorio, que disminuye la calidad de imagen. Vía aérea principal permeable. No se observa focos de condensación. Atelectasia basal derecha. Leve engrosamiento septal liso pulmonar bilateral, compatible con edema. Derrame pleural derecho leve a moderado, sin signos de organización, mayor que en examen previo. No se observa neumotórax. Grandes vasos mediastínicos permeables y de calibre normal. Corazón sin cambios, no se observa derrame pericárdico. Catéter central periférico derecho con extremo en vena cava superior. Malformación vascular arteriovenosa en las partes blandas de la pared torácica superior y lateral izquierda. Algunos linfonodos axilares levemente aumentados de tamaño. Adenopatía paracardíaca derecha de 8 mm. Fractura del cuerpo del esternón, con disminución significativa del componente de partes blandas hemático asociado visto previamente. No se observa colecciones líquidas. Acuñamiento del cuerpo vertebral T12, con leve pérdida del alineamiento del muro posterior vertebral.